Descripción de hallazgos:
Se logra adecuado contraste a nivel de arteria pulmonar y ramas segmentarias. No se observan defectos de llene sugerentes de trombos. Arteria pulmonar a nivel de la bifurcación de calibre normal. Adecuada relación Aorta / A. Pulmonar. Cámaras cardiacas izquierdas aumentadas de tamaño a expensas de aurícula izquierda. Relación VD/VI menor a 1. Árbol tráqueo-bronquial principal permeable.Secresiones bronquiales. Densidad en el lumen del bronquio fuente izquierdo. Grandes vasos mediastínicos de trayecto y calibre normal. Ateromatosis cálcica marginal del cayado, aorta descendente y arteria subclavia izquierda. Pulmones bien insuflados, sin imágenes de condensación ni nódulos. Leve presencia de retículo a nivel basal de predominio periférico bilateral. No se observa derrame pleural. No se observa linfonodos mediastínicos aumentados de tamaño. Fenómenos degenerativos discales dorsolumbares.

Impresión:
Examen sin evidencia para tromboembolismo pulmonar. Opacidades reticulares pulmonares bilaterales, pueden estar en contexto de enfermedad pulmonar difusa. Controlar. Densidad en el lumen del bronquio fuente izquierdo, puede corresponder a un nódulo o a secresiòn. Controlar.